Hallazgos: Se obtuvo una buena representación del tronco y las ramas de la arteria pulmonar. No se observan defectos de llene sugerentes de trombo. Aumento del calibre del tronco de la arteria pulmonar que alcanza 3,1 cm. La relación entre el diámetro y el ventrículo derecho y el ventrículo izquierdo es menor a uno. No se identifica derrame pericárdico ni derrame pleural. Múltiples focos fibrosis pulmonar bilateral de distribución parcheada bilateral, que no sigue una distribución apicoposterior, peribroncovascular. Nódulo subpleural basal anteromedial izquierdo, de 6 mm de diámetro. No se identifican focos de condensación ni signos de neumotórax. El calibre de las arterias bronquiales se encuentra dentro de límites normales. Nódulo suprarrenal izquierdo con densidad adiposa que mide 16 mm. Incidentalmente se identifican múltiples lesiones focales hepáticas hipodensas.
Impresión: Examen negativo para TEP. Focos de fibrosis pulmonar bilateral asociado a bronquiectasias por tracción en patrón no UIP. Dentro de los diagnósticos diferenciales se sugiere considerar fibrosis secundaria a drogas o a quimioterapia. Nódulo pulmonar basal anteromedial izquierdo de naturaleza indeterminada. Nódulo suprarrenal izquierdo, probablemente un adenoma. Lesiones focales hepáticas. Se sugiere caracterizar con tomografía computada de abdomen y pelvis dado los antecedentes clínicos.